INFORME DE TC DE TÓRAX

DESCRIPCIÓN DE HALLAZGOS:
Arbol traqueobronquial principal permeable, con secreciones en la traquea. Dilatación de aorta ascendente, mide hasta 4,3 cm. Aorta descendente de calibre normal, mide 2,2 cm. Tronco de la arteria pulmonar de calibre normal, mide 28 mm. Defecto de llene en arterias segmentarias para el LID. Pulmones adecuadamente insuflados, con focos de atelectasias subsegmentaria bibasales. Nódulos pulmonares de 4 mm o menos, sin cambios. No se identifican linfonodos mediastínicos aumentados de tamaño. No se observa derrame pleural. Corazón de tamaño normal. La relación VD/VI es menor de 1. No se observa derrame pericárdico. Ateromatosis cálcica de arco aórtico y de arterias coronarias. Como hallazgo incidental se observa la glándula tiroides aumentada totalmente de tamaño, mide hasta 7 mm a nivel del istmo, de estructura heterogénea.

IMPRESIÓN:
Tromboembolismo pulmonar segmentario sin signos de sobrecarga ventricular derecha. Control de nódulos pulmonares, de características benignas, sin cambios respecto a examen previo. Leve dilatación de la aorta ascendente. Ateromatosis cálcica aórtica y de arterias coronarias. Bocio tiroideo.